Descripción de hallazgos: Tráquea y bronquios de calibre en normal, permeables. No se identifican imágenes de condensación. Nódulo de 4 mm en lóbulo superior derecho morfología triangular (imagen 78) e imagen nodular de 5 mm en lóbulo inferior derecho (imagen 142), sin variación de tamaño. Nódulo parcialmente calcificado adyacente en segmento superior del lóbulo inferior derecho, sin cambios. No se han agregado nuevas lesiones nodulares pulmonares. Leve enfisema paraseptal y mínimo centroacinar estable. Superficies pleurales y pericardio sin alteraciones. Corazón de tamaño normal. Aorta elongada y con leve dilatación, con calibre máximo en aorta ascendente distal hasta 43 mm de diámetro, presenta algunas placas ateromatosas parcialmente calcificadas en el cayado y aorta descendente. Linfonodos mediastínicos menores de 10 mm. No se han agregado lesiones óseas agresivas evidentes en esqueleto torácico.
Impresión: Nódulos pulmonares derechos, sin cambios. Leve enfisema pulmonar, estable. Examen sin variaciones significativas respecto del control previo.